TC de tórax

Hallazgos:
Traquea en vaina de sable. Engrosamiento difuso de la vía aérea. Bronquiectasias cilíndricas y varicosas bilaterales, más acentuadas en lóbulos inferiores, asociado a extensas areas de menor densidad vascular, especialmente en LID. Opacidades cicatriciales en ápices pulmonares. Nódulos sólidos en el segmento inferior de la língula y segmento basal anteromedial izquierdo de hasta 8 mm. Derrame pleural derecho laminar. Corazón de tamaño normal. Pericardio sin alteraciones. Grandes vasos mediastínicos de calibre normal. El tronco de la arteria pulmonar mide 23 mm. Placas de ateroma calcificadas en aorta torácica y ramas supraaórticas. Linfonodos cervicales inferiores y supraclaviculares izquierdos, prevascular, hiliares derechos y retrocrural, de hasta 10 mm. No se observa engrosamiento parietal del esófago torácico. No se visualizan lesiones óseas destructivas.

Impresión:
Nódulos pulmonares izquierdos, de aspecto indeterminado. Adenopatías cervicales inferiores, mediastínicas e hiliares. Signos de enfermedad de la vía aérea, con bronquiectasias cilíndricas y varicosas bilaterales y signos de bronquilitis obliterativa. Leve derrame pleural derecho. Ateroesclerosis de aorta torácica y ramas supraaórticas.